TC de tórax
Descripción de hallazgos: Árbol tráqueo-bronquial principal permeable. Múltiples focos de condensación y opacidades en vidrio esmerilado, mal definidos, de predominio peribroncovascular, que comprometen todos los lóbulos pulmonares, algo mayores a izquierda. Derrame pleural izquierdo moderado, con signos de loculación, destacando un pequeño bolsillo en el receso mediastínico anterior de aproximadamente de 18 x 13 mm,, este último con realce de las hojas pleurales. Leve derrame pericárdico. Grandes vasos mediastínicos de trayecto y calibre normal. Corazón de tamaño normal. Múltiples adenopatías mediastínicas e hiliares derechas de hasta 12 mm y otras de 6 mm en la cadena mamaria interna izquierda y paracardíacas izquierdas. No se observan lesiones óseas traumáticas ni destructivas.
Impresión diagnóstica: Focos de condensación y opacidades en vidrio esmerilado multifocales, que podría estar en contexto de cuadro inflamatorio - infeccioso. Moderado derrame pleural izquierdo, loculado. Adenopatías mediastínicas e hiliares bilaterales y mamarias internas y paracardíacas izquierdas.